Informe de TC de tórax

Hallazgos:
Árbol traqueo bronquial principal permeable. No se observan imágenes de condensación. Pequeños nódulos pulmonares bilaterales menores a 3 mm, sin cambios (imágenes derechas: 101, 231, 261 y a izquierda: 172). Superficie pleural y pericardio sin alteraciones. Corazón aumentado de tamaño a expensas de ambas aurículas. Aorta y arteria pulmonar de trayecto y calibre conservados. Calcificaciones parietales aórticas y de arterias coronarias. Linfonodo hilio derecho prominente, sin variaciones. El esqueleto torácico no presenta lesiones traumáticas ni infiltrativas evidentes.

Impresión diagnóstica:
Pequeños nódulos pulmonares menores a 3 mm de aspecto benigno (estables en dos años de seguimiento). Ateromatosis de la aorta y arterias coronarias. Dilatación biauricular.